TC DE TÓRAX
HALLAZGOS: Árbol tráqueo-bronquial principal permeable. Grandes vasos mediastínicos de trayecto y calibre normal. Tronco de arteria pulmonar de calibre normal, mide 27mm. Pulmones bien insuflados. Banda de aspecto cicatricial en lóbulo medio. Nódulo de 3 mm en el segmento apicoposterior del LSI, sin cambios respecto a examen previo. No se observa derrame pleural. No se observa linfonodos mediastínicos aumentados de tamaño. Corazón de tamaño normal.
IMPRESIÓN DIAGNÓSTICA: Nódulo del LSI, sin cambios respecto a examen previo.